TC DE TÓRAX
HALLAZGOS: Se obtiene contraste adecuado de la arteria pulmonar y sus ramas. El tronco de la arteria pulmonar se observa de calibre normal. No se identifica defecto de llene sugerente de trombo. El árbol traqueobronquial principal se observa permeable. Cámaras cardiacas de tamaño normal. Relación ventrículo derecho-ventrículo izquierdo menor a uno. No se observa derrame pleural. No se observa derrame pericárdico.
IMPRESIÓN: Examen negativo para tromboembolismo pulmonar.